INFORME DE TC DE TÓRAX

DESCRIPCIÓN DE HALLAZGOS:
Árbol tráqueo-bronquial principal permeable. Engrosamiento difuso de las paredes bronquiales, sin cambios. Las áreas de vidrio esmerilado de similar extensión que en estudio previo. Los nódulos pulmonares bilaterales, a derecha (img 90 y 102) e izquierda (img 71 y 76), sin cambios. Tampoco hay cambios significativos de los otros nódulos de menor tamaño. Las bronquiectasias por tracción y el restante compromiso intersticio - alveolar bilateral con nódulos se ha mantenido de similares características. Ha aparecido una imagen quística pulmonar de 8 mm en relación opacidad lineal del segmento basal lateral del lóbulo inferior izquierdo (imagen 106), inespecífica. No se observa derrame pleural. Pericardio sin alteraciones. Corazón de tamaño normal. Vasos del mediastino permeables y de calibre normal. Calcificaciones parietales aórticas. Linfonodos mediastínicos de similar número y tamaño respecto a estudio previo. Esqueleto torácico sin lesiones traumáticas ni infiltrativas evidentes. Reservorio subcutáneo pectoral izquierdo con catéter con extremo distal en vena innominada. Hernia hiatal deslizamiento.

IMPRESIÓN DIAGNÓSTICA:
Áreas de vidrio esmerilado y nódulos pulmonares sin cambios significativos respecto a estudio previo. Calcificaciones parietales aórticas Pequeña hernia hiatal.